TOMOGRAFÍA COMPUTADA DE TÓRAX

HALLAZGOS:
Aorta torácica de calibre normal, alcanzando 27 mm segmento ascendente y 19 mm segmento descendente, no presenta engrosamiento parietal. Arterias coronarias de origen convencional sin alteraciones. Troncos supraaórticos en secuencia origen convencional, de calibre normal sin áreas de oclusión ni estenosis. Arteria pulmonar de calibre normal, permeable. Corazón de tamaño global conservado. Vía venosa desde extremidad superior derecha con extremo en la unión cavo atrial. No hay derrame pleural ni pericárdico. Vía aérea central permeable. Parénquima pulmonar poco insuflado, presentando nódulo de 7 mm en lóbulo inferior derecho (imagen 190), sin cambios significativos. Opacidades aplanadas en segmento inferior de la língula y lóbulo inferior izquierdo. Múltiples opacidades nodulares parcialmente delimitadas en ambos lóbulos superiores, que han aumentado en número con respecto estudio previo (nódulos nuevos de entre 4 y 6 mm: Imagen 75, 104 en lóbulo superior izquierdo, imagen 88, 92, 100 en lóbulo superior derecho). Engrosamiento de septos interlobulillares y opacidad en vidrio esmerilado de predominio lóbulos superiores, sin cambios significativos. Cambios post quirúrgicos caracterizado por burbujas de gas y liquido laminar en la parte blandas, y un defecto óseo en manubrio esternal lateralizado a derecha.

IMPRESIÓN:
Estudio sin evidentes cambios inflamatorios de la pared vascular en el tórax. Múltiples nódulos pulmonares de predominio lóbulos superiores, que han aumentado respecto a estudio previo. Fenómenos atelectásicos en la base pulmonar izquierda. Cambios postquirúrgicos en manubrio esternal. Resto sin cambios.